Tomografía computada de tórax
Descripción de hallazgos: Traquea y bronquios principales permeables. Se observan algunas densidades compatibles con secreciones en el lumen traqueal. Numerosos nódulos pulmonares de hasta 6 mm, bilaterales, de distribución perilinfática, de predominio en lóbulos superiores, muchos de ellos calcificados. Opacidades lineales en ambos lóbulos superiores, de aspecto secuelar. Corazón de tamaño normal. Estructura vasculares mediastínicas sin alteraciones, salvo ateromatosis cálcica del cayado aórtico y tronco arterial braquiocefálico derecho. Adenopatías mediastínicas, la mayor de ellas paraaórtica izquierda subcarinal de 2.8 cm de diámetro mayor. Adenopatías hiliares bilaterales. No se observa derrame pleural.
Impresión: Múltiples nódulos pulmonares bilaterales de distribución perilinfática, compatibles con neumoconiosis. Adenopatías hiliares y mediastínicas, pudieran estar dentro del contexto de una neumoconiosis, sin poder descartar desorden linfoproliferativo.